Descripción de hallazgos: Secreciones en la tráquea. Leve engrosamiento de las paredes bronquiales, inespecífico. Atelectasias subsegmentarias de la língula. Enfisema pulmonar centrolobulillar y paraseptal mayor en la regiones superiores. Han disminuido las opacidades centrolobulillares de los lóbulos inferiores, actualmente tenues. Nódulo sólido de 10 mm en el segmento apical del lóbulo superior derecho, sin cambios (imagen 52). Otro nódulo de similares características en segmento superior del LID (imagen 125), parcialmente comparable por el distinto grosor de corte, mide hasta 12 mm. No se observan imágenes de condensación. Superficies pleurales y pericardio sin alteraciones. Corazón de tamaño normal. Calcificación de las arterias coronarias. Grandes vasos mediastínicos de trayecto y calibre conservados. Como variante anatómica se aprecia origen común de la carótida izquierda en el tronco braquiocefálico. No se observan adenopatías mediastínicas según criterio de tamaño. No se identifican lesiones óseas traumáticas ni destructivas. Catéter con reservorio en hemitórax superior derecho con extremo en las ubicado en vena cava superior. Hallazgos: Nódulo pulmonar superior derecho sin cambios significativos. El nódulo del lóbulo inferior no es comparable. No se observa aparición de otros nódulos Disminución de la opacidades en vidrio esmerilado de los lóbulos inferiores visible previamente.